TC DE TÓRAX

HALLAZGOS:
Vía aérea central permeable. No se observan focos de condensación. No han aparecido nódulos pulmonares de aspecto sospechoso. Bandas atelectásicas bibasales y tenues opacidades en vidrio esmerilado en los lóbulos inferiores que pudieran ser hipoventilatorias. Mínimo enfisema pulmonar paraseptal. Superficies pleurales y pericardio sin alteraciones. Corazón de tamaño conservado. VI con hipodensidad apical, sin cambios. Grandes vasos mediastínicos de trayecto y calibre conservado. Placas de ateroma aórticas y en troncos supraaórticos mixtas, con pequeña placa ulcerada en aorta descendente, sin cambios. No se observan adenopatías mediastínicas, hiliares ni axilares. Esqueleto torácico sin lesiones de aspecto destructivo. Foco de enostosis en cuerpo vertebral dorsal medio.

IMPRESIÓN:
Sin evidencias de diseminación torácica. Resto sin nuevos hallazgos.